TC de tórax
Hallazgos: Examen técnicamente adecuado, con buena opacificación de la arteria pulmonar y sus ramas. No se observan defectos de llene en el árbol arterial pulmonar compatibles con trombos. Tronco de la arteria pulmonar mide 32 mm de diámetro. Cámaras cardiacas de tamaño conservado, con relación VD/VI menor a 1. Corazón de tamaño normal. Se observa ateromatosis cálcica en arterias coronarias. Leve derrame pericárdico. Grandes vasos mediastínicos sin alteraciones. No se observan linfonodos mediastínicos aumentados de tamaño. Árbol traqueo-bronquial principal permeable. Pulmones adecuadamente insuflados. Se observa foco de condensación en lóbulo superior derecho. Pequeñas bandas atelectásicas subsegmentarias basales bilaterales. Superficies pleurales sin alteraciones.
Impresión: Examen sin signos actuales de tromboembolismo pulmonar. Foco de condensación en lóbulo superior derecho. Bandas atelectásicas subsegmentarias basales bilaterales Signos de hipertensión pulmonar. Leve derrame pericárdico. Ateromatosis cálcica de arterias coronarias.